Informe de TC de tórax
Descripción de hallazgos: Sonda enteral avanzada hasta abdomen. Su extremo distal no es visible en esta proyección. Opacidad difusa en ambos hemitórax, con aspecto de derrame pleural. Banda atelectásica basal derecha.